Antecedentes:
Ca de próstata etapa IV en TDA. Elevación de PSA pese a TDA, progresión?

Hallazgos:
Árbol traqueo-bronquial principal permeable. Bandas atelectásicas subsegmentarias lineales bibasales. Nódulos pulmonares calcificados bilaterales de aspecto benigno (imágenes 87, 96, 154). Nódulo en vidrio esmerilado de 3 mm en el lóbulo superior derecho (imagen 74), inespecífico. Mínimo enfisema centrolobulillar Superficies pleurales y pericardio sin alteraciones. Corazón de tamaño normal. Grandes vasos mediastínicos de calibre y trayecto conservados. Ateromatosis aortocoronaria y de vasos supraaórticos. No se observan linfonodos mediastínicos aumentado de tamaño. Múltiples lesiones escleróticas nodulares de la columna dorso lumbar, costales bilaterales y escapular izquierda, con áreas de mayor extensión de esclerosis en las vértebras T8 y T9, hallazgos que sugieren diseminación ósea de primario conocido.

Impresión:
Múltiples lesiones óseas escleróticas compatibles con focos de diseminación de primario conocido. Enfisema centrolobulillar leve. Ateromatosis aortocoronaria y de vasos supraaórticos.